TC de tórax
Descripción de hallazgos: Examen técnicamente adecuado, con buena opacificación de la arteria pulmonar y sus ramas. Persiste el defecto de llenado en la rama arterial para segmento basal posterior del lóbulo inferior derecho, se observa disminución de calibre y discreto flujo filiforme respecto al previo, compatible con trombo crónico. No se identifican nuevos defectos de llenado. Tronco de la arteria pulmonar de calibre normal, mide 25 mm a nivel de la bifurcación. Cavidades cardíacas de tamaño normal, sin desviación del septo y con relación VD/VI menor a 1. Calcificaciones de vasos coronarios. Grandes vasos mediastínicos de calibre trayecto normales. Ateromas mixtos parcialmente calcificadas en arco aórtico y vasos supraaórticos. Reservorio de quimioterapia en la región pectoral derecha con extremo distal del catéter en vena cava superior. Superficies pleurales y pericardio sin alteraciones. No se observa derrame pleural. Árbol traqueobronquial principal permeable. Han disminuido de tamaño los dos pequeños focos de condensación basales derechos, actualmente de aspecto atelectásico. No se observan nódulos sospechosos. Pequeños nódulos apicales derechos estables. Trazas de enfisema centrilobulillar, sin cambios. No se observan linfonodos mediastínicos ni hiliares aumentados de tamaño. Numerosas lesiones mixtas lítico-escleróticas en los cuerpos vertebrales desde T5 a distal y en algunos elementos posteriores, esternón y arcos costales, que impresionan sin variaciones significativas respecto al estudio previo. Estabilidad de la fractura de la plataforma inferior de T11.
Impresión: Tromboembolismo pulmonar crónico segmentario basal posterior derecho. Menor tamaño de los focos de condensación basales derechos sugerente de pequeños infartos. Resto sin cambios significativos que consignar.